Tomografía computada de tórax
Descripción de hallazgos: Vía aérea principal permeable, con algunas secreciones traqueales. No se observa imágenes de condensación ni nódulos sospechosos. Superficies pleurales y pericardio sin alteraciones. Corazón de tamaño normal. Grandes vasos mediastínicos de calibre y trayecto normales, permeables. El tronco de la arteria pulmonar mide 26 mm. No se observa dilatación de arterias bronquiales. No se identifican linfonodos mediastínicos ni axilares aumentados de tamaño. No se observan lesiones óseas traumáticas ni destructivas. Nódulo sólido subcutáneo profundo en la región dorsal superior izquierda de 9 mm, sin alteración del tejido adiposo circundante.
Impresión: Pequeño nódulo subcutáneo profundo dorsal superior izquierdo, inespecífico. Resto del examen sin hallazgos significativos.